Informe de TC de tórax
Hallazgos: Vía área principal permeable. Pequeño traqueocele posterolateral superior derecho. Han desaparecido tenues imágenes nodulares visibles en tomografía previa. Atelectasias subsegmentarias en lóbulos inferiores en franca regresión. Grandes vasos mediastínicos sin cambios. Tronco arteria pulmonar de 30 mm. Destaca aumento de tamaño de la silueta cardiaca. No se observa derrame pericárdico. Linfonodos mediastínicos de tamaño normal. Fractura antigua de 5to arco costal anterior izquierdo. Pequeña hernia hiatal por deslizamiento. Clips quirúrgicos en lecho vesicular.
Impresión: Control de opacidad nodular focal basal derecha, de menor tamaño que en examen previo, de aspecto residual. Por su evolución, posiblemente corresponda a lesión post inflamatoria. Atelectasias bibasales.